Hallazgos:
Árbol traqueo-bronquial principal permeable. No se observa imágenes de condensación. Dos nódulos pulmonares en vidrio esmerilado de 6 mm y 5 mm ubicados en el segmento apicoposterior de LSI (Imágenes 74 y 78). Otra opacidad nodular periférica en vidrio esmerilado de 8 mm en el segmento apicoposterior de lóbulo superior izquierdo (imagen 93). Superficies pleurales y pericardio sin alteraciones. Corazón de tamaño normal. Grandes vasos mediastínicos de calibre y trayecto normales. No se observa linfonodos mediastínicos ni axilares aumentados de tamaño. Esqueleto torácico sin lesiones traumáticas ni destructivas. Algunas imágenes ovaladas hipodensas hepáticas, de aspecto quístico, la mayor mide hasta 29 mm.

Impresión:
Nódulos pulmonares subsólidos en lóbulo superior izquierdo, se sugiere controlar en 3 a 6 meses.